Hallazgos: Árbol traqueobronquial principal permeable. Artefacto de movimiento hacia las bases. Pulmones hipoinsuflados. No se identifican imágenes de condensación. Banda parenquimatosa asociada a un nódulo 4 mm en el lóbulo inferior derecho (imagen 138). Leve retículo en los lóbulos basales posteriores, en contexto de hipoinsuflación. Superficies pleurales y pericardio sin alteraciones. Corazón de tamaño normal. Grandes vasos mediastínicos de calibre conservado. Aorta alongada. Linfonodos paratraqueal izquierdo y subaortico menores de 10 mm en su eje corto. Pequeños nódulos tiroideos, menores de 10 mm. Cambios degenerativos en columna dorsal.
Impresión: Pequeño nódulo derecho inespecífico.